TC de tórax
Descripción de hallazgos: Examen técnicamente adecuado, con buena opacificación de la arteria pulmonar y sus ramas. Defectos de llene endoluminal centrales dilatación en rama pulmonar principal izquierda, lobar inferior izquierda y segmentarias del lóbulo superior izquierdo y basal posterior derecha. Cámaras cardiacas de tamaño conservado, con relación VD/VI < 1. Aorta ascendente mide 41 mm de diámetro. Placas de ateroma calcificadas parietales aórticas. Tronco de arteria pulmonar mide 29 mm, de calibre normal. No se observa linfonodos mediastínicos aumentados de tamaño. No se observa derrame pleural. Pericardio sin alteraciones. Árbol traqueo-bronquial principal permeable. No se observa imágenes de condensación. Pequeños nódulos pulmonares de 4 mm en segmento apical del LSD (imagen 80), de 3 mm en segmento superior del LID (imagen 162) y en el segmento apicoposterior de lóbulo superior izquierdo (imagen 59) y de 2 mm en lóbulo medio (imagen 189). Esqueleto torácico sin lesiones.
Impresión: Tromboembolismo pulmonar bilateral lobar izquierdo y segmentario bilateral, sin signos de sobrecarga ventricular derecha. Dilatación de aorta ascendente. Pequeños nódulos pulmonares bilaterales, inespecíficos.